TC DE TÓRAX

ANTECEDENTES CLÍNICOS: Nódulo pulmonar. Tabaquismo. ICC. HALLAZOS: Árbol traqueo-bronquial principal permeable. Nódulo pulmonar sólido en el segmento apical del lóbulo superior derecho, de contornos bien definidos, parcialmente calcificado, mide 15 mm de diámetro máximo. Otro nódulo sólido de 6 mm en el mismo segmento. Leve enfisema centrolobulillar y paraseptal de predominio en lóbulos superiores. Engrosamiento septal bibasal, mayor a derecha. Moderado derrame pleural derecho, con densidad cercana al agua, presenta contornos convexos en su porción superior. Leve derrame pleural izquierdo. Atelectasia parcial del lóbulo inferior derecho. Leve derrame pericárdico. Corazón aumentado de tamaño. Calcificaciones coronarias. Grandes vasos mediastínicos de calibre y trayecto normales. Ateromatosis cálcica de la aorta. Linfonodos mediastínicos de hasta 12 mm. Esqueleto torácico sin lesiones traumáticas ni destructivas.

IMPRESIÓN DIAGNÓSTICA:
Moderado derrame pleural derecho, con algunos signos de loculación y leve derrame pleural izquierdo. Nódulos pulmonares derechos de aspecto indeterminado. Derrame pericárdico. Cardiomegalia. Algunos signos de edema intersticial pulmonar. Enfisema pulmonar. Ateromatosis coronaria.